Tomografía computada de tórax
Descripción de hallazgos: Examen técnicamente adecuado, con buena opacificación de la arteria pulmonar y sus ramas. Se observan defectos de llene compatibles con trombos en la rama del segmento basal anterior y en la rama común de los segmentos basal lateral y basal posterior del LID. Tronco de la arteria pulmonar de 20 mm de diámetro. Relación VD/VI < 1. Ambos valores en rango normal. Grandes vasos mediastínicos sin alteraciones. Corazón de tamaño normal. Linfonodos mediastínicos de tamaño conservado. Nódulos tiroideos bilaterales, el mayor a derecha de 15 mm. Superficies pleurales y pericardio sin alteraciones. Árbol traqueo-bronquial principal permeable. Pulmones adecuadamente insuflados, sin imágenes de condensación ni nódulos sospechosos. Esqueleto torácico sin alteraciones significativas.
Impresión: Tromboembolismo pulmonar segmentario derecho, sin signos de hipertensión pulmonar ni sobrecarga ventricular derecha. Nódulos tiroideos.